Hallazgos:
Se logra adecuado contraste a nivel de arteria pulmonar y ramas segmentarias. No se observa defectos de llene sugerentes de trombos. Arteria pulmonar a nivel de la bifurcación de calibre normal. Cámaras cardiacas de tamaño normal, sin desviación de septo y con relación VD/VI menor a 1. Botón de quimioterapia derecho con el extremo del catéter subclavio en la vena cava superior. Restantes vasos mediastínicos de calibre normal. Carótida común izquierda con origen común con el tronco arterial braquiocefálico derecho. Placas parietales calcificadas en el arco aórtico y en el origen de la arteria subclavia izquierda. Masa en el segmento superior del lóbulo inferior derecho, de 58 x 44 mm en sus diámetros mayores, que amputa el bronquio segmentario homónimo, con densidad de partes blandas, realce periférico y centro hipodenso, con una pequeña calcificación en su interior. Nódulos sólidos de distribución al azar en todos los lóbulos, de diferentes tamaños, el mayor en el segmento basal posterior del lóbulo interior derecho, de 15 x 19 mm. Tenue vidrio esmerilado bilateral difuso de predominio central asociado a engrosamiento septal, mayor en los lóbulos superiores. No se observa derrame pleural. Adenopatías mediastínicas de hasta 13 mm en los grupos prevascular y paratraqueales inferiores derecho e izquierdo. Adenopatías hiliares bilaterales, algunas con calcificaciones a derecha. Lesiones líticas en el origen del arco posterior de la 7° costilla izquierda y en el segundo arco costal anterior derecho, con componente de partes blandas asociado. Masas suprarrenales bilaterales.

Impresión diagnóstica:
Examen sin evidencias de tromboembolismo pulmonar. Masa pulmonar en el lóbulo inferior derecho, asociada a nódulos pulmonares bilaterales, adenopatías hiliares y mediastínicas y lesiones líticas costales bilaterales, compatibles con implantes secundarios. Masas suprarrenales bilaterales, de aspecto secundario. Ateromatosis aortica y subclavia izquierda.